DESCRIPCIÓN DE HALLAZGOS: Examen técnicamente adecuado, con buena opacificación de la arteria pulmonar y sus ramas. No se observan defectos de llene en el árbol arterial pulmonar compatibles con trombos. Tronco de la arteria pulmonar de 33 mm de diámetro, mayor que en estudio previo. Cámaras cardiacas de tamaño conservado, con relación VD/VI < 1. Ateromatosis aortica con algunos trombos murales irregulares, que no determinan estenosis significativa. Adenopatía paratraqueal inferior izquierda de 16 mm. Moderado derrame pleural bilateral, mayor a derecha, sin signos de loculación, de mayor cuantia con respecto al estudio previo. Mínimo derrame pericardico, sin cmabios. Árbol traqueo-bronquial principal permeable. Múltiples opacidades en vidrio esmerilado de distribución perihiliar y en zonas dependientes asociado a engrosamiento septal liso. Esqueleto torácico sin lesiones.
IMPRESIÓN: Examen sin evidencias de tromboembolismo pulmonar. Múltiples opacidades en vidrio esmerilado asociado a engrosamiento septal, sugerente de congestión pulmonar, de mayor cuantia con respecto a estudio previo. Moderado derrame pleural bilateral, mayor que en estudio previo. Dilatación del tronco de la arteira pulmonar, que puede estar en contexto de hipertensión pulmonar. Adenopatía paratraqueal inferior izquierda. Mínimo derrame pericardico. Ateromatosis aortica con trombos murales.